Tomografía computada de tórax

Hallazgos:
Tráquea y bronquios principales permeables. Pulmones poco insuflados, opacidad hipo ventilatoria basal posterior bilateral, que se revierte al adquirir en prono. Enfisema pulmonar leve de distribución paraseptal y predominio en lóbulos superiores. El nódulo del lóbulo inferior izquierdo ha disminuido significativamente de tamaño, actualmente se ve representado por opacidad de 1 mm (imagen 123). Nódulo subpleural de 4 mm en lóbulo inferior izquierdo (imagen 181), sin cambios al igual que otros pequeños nódulos menores. No se demostró nuevos nódulos pulmonares. Corazón y vasos mediastínicos de calibre y trayecto normal, moderada calcificación aortocoronaria. No se demostró adenopatía mediastínicas. Superficies pleurales, pericardio sin alteraciones. No observo lesiones óseas destructivas.

Impresión diagnóstica:
Pequeños nódulos pulmonares de naturaleza indeterminada, uno de los cuales ha disminuido de tamaño, resto permanece estable. Ateromatosis aortocoronaria.